Tomografía computada de tórax

Hallazgos:
Examen técnicamente adecuado, con buena opacificación de la arteria pulmonar y de sus ramas. Pequeño defecto de llene en rama subsegmentaria para el segmento posterior del lóbulo inferior derecho, sugerente de trombo agudo. Tronco de la arteria pulmonar de 25 mm de diámetro. Cámaras cardiacas de tamaño conservado, con relación VD/VI < 1. Grandes vasos mediastínicos sin alteraciones. No se observan linfonodos mediastínicos mayores de 10 mm. Superficies pleurales y pericardio sin alteraciones. Árbol traqueo-bronquial principal permeable. Escaso contenido de partes blandas en el tercio superior traqueal, posiblemente secreciones. Moderada progresión del compromiso pulmonar bilateral, caracterizado por desarrollo de focos de condensación en las áreas previamente de vidrio esmerilado en ambos lóbulos superiores, con similares características del compromiso en los lóbulos inferiores. Esqueleto torácico sin lesiones de aspecto agresivo.

Impresión:
Hallazgos sugerentes de tromboembolismo pulmonar agudo de rama subsegmentaria basal derecha, sin signos de sobrecarga ventricular. Moderada progresión del compromiso pulmonar bilateral en los lóbulos superiores.